Tomografía computada de tórax

Descripción de hallazgos:
Arteria pulmonar y sus ramas lobares y segmentarias permeables, de calibre y trayecto conservados, sin imágenes intraluminales sugerentes de trombos. Aorta de trayecto y calibre normales Cavidades cardíacas de características habituales. Relacion VD/VI menor a 1 No observo linfonodos mediastinicos aumentados de tamaño. Tráquea y bronquios principales permeables. Atelectasias pasivas bibasales, mayor a derecha. Foco de condensacion en el segmento basal posterior del lóbulo inferior derecho. Nodulo de 2,2 cm de diámetro en la mama izquierda

Impresión diagnóstica:
Exámen sin signos actuales de TEP hasta ramas segmentarias. Atelectasias pasivas bibasales y foco de condesacion del LID ¿neumonia? Nodulo mamario izquierdo